Hallazgos:
Árbol traqueo bronquial principal permeable. Dos nódulos de aspecto indeterminado en segmento apical del lóbulo superior derecho de 7.5 y 4 mm respectivamente. Foco de relleno alveolar laminar de base pleural en segmento lateral de lóbulo medio derecho. Bandas atelectásicas bibasales. Enfisema centrolobulillar y paraseptal bilateral, más acentuado en lóbulos superiores. Derrame pleural laminar izquierdo. Vasos torácicos principales de calibre conservado. Placas de ateroma calcificado en cayado de la aorta y aorta descendente así como también en origen de sus ramas principales. Tronco de arteria pulmonar de calibre normal. Corazón de tamaño normal. Linfonodo mediastinico paracardíaco derecho aumentado de tamaño.

Impresión diagnóstica:
Pequeños nódulos de aspecto indeterminado en lóbulo superior derecho que podrían corresponder a implantes secundarios. Extenso enfisema centrolobulillar y paraseptal bilateral de predominio en lóbulos superiores. Foco de condensación periférico en el lóbulo medio. Adenopatía paracardiaca derecha.